Tomografía computada de tórax

Descripción de hallazgos:
Tráquea y bronquios principales permeables. Bronquiectasias cilíndricas finas en la língula y lóbulo inferior derecho asociado a focos centro-lobulillares en árbol en brote y pequeños focos de consolidación, uno de ellos de aspecto nodular en el lóbulo superior derecho, mide 7 mm. Ganglios mediastínicos de hasta 8 mm. en ubicación paratraqueal inferior con hilio adiposo conservado. Calcificaciones del arco aórtico, corazón de tamaño normal. No hay derrames pleural ni pericardico.

Impresión diagnóstica:
Finas bronquiectasias en ubicación descritas asociadas a focos de consolidación de pequeño tamaño y opacidades en árbol en brote, que dentro de otras posibilidades diagnósticas plantea infección por micro-bacterio atípico, el foco de consolidación nodular del lóbulo superior derecho se sugiere controlar con tomografía computada en seis meses.